INFORME DE TC DE TÓRAX

DESCRIPCIÓN DE HALLAZGOS:
Arbol traqueobronquial principal permeable. Derrame intracisural en la cisura menor adoptando una forma fusiforme. En ambos pulmones se observa densidades reticulares y líneas irregulares de distribución preferentemente cortical y basal con algunas imágenes aisladas de bronquiolectasias por tracción. En la base izquierda se observa además una placa de engrosamiento pleural con calcificaciones en su espesor, hacia la cual convergen estructuras broncovasculares en forma de curvilínea. En ambos lóbulos inferiores y en lóbulo medio y língula se observa también algunas bandas parenquimatosas densas. Placa de engrosamiento pleural difuso en la base derecha. Abundantes placas calcificadas en las paredes aórticas. Calcificaciones en arterias coronarias. Cámaras cardiacas discretamente aumentadas de tamaño.

IMPRESIÓN DIAGNÓSTICA:
Las alteraciones descritas son compatibles con asbestosis y enfermedad pleural relacionada al asbesto. Derrame pleural intracisural derecho. Ateromatosis cálcica aórtica coronaria.